HALLAZGOS: Árbol traqueo-bronquial principal permeable, con tubo traqueal a 47 mm de la carina. El leve engrosamiento bronquial. Patrón de atenuación en mosaico, similar a estudios anteriores. No se observan imágenes de condensación. Nódulo subsólido de 4 mm en el segmento apicoposterior del lóbulo superior izquierdo (Imagen 97), sin cambios. Superficies pleurales y pericardio sin alteraciones. Corazón de tamaño normal. Grandes vasos mediastínicos de trayecto y calibre normales. Ateromatosis aortica leve. No se observan linfonodos mediastínicos aumentados de tamaño. No se observan lesiones óseas torácicas traumáticas ni infiltrativas.
IMPRESIÓN DIAGNÓSTICA: Sin signos de enfermedad metastásica. Pequeño nódulo superior izquierdo inespecífico, sin variaciones. Signos de enfermedad obstructiva de la vía aérea distal. Ateromatosis aortica leve.